Informe de TC de tórax
Descripción de hallazgos: Se logra buena opacificación de la arteria pulmonar y sus ramas. Dilatación y defectos de llene centrales en rama lobar superior derecha con extensión a sus ramas segmentarias, en ramas segmentarias y subsegmentarias del LID, en ramas segmentarias para el LSI, língula y segmentos basales del LII, compatibles con trombos. El tronco de la arteria pulmonar mide 30 mm y existe leve dilatación de sus ramas principales. Leve dilatación del ventrículo derecho, con relación VD / VI mayor a 1, sin desviación septal. No se observa derrame pericárdico. El resto de los grandes vasos mediastínicos son de calibre y trayecto conservados. No se observan linfonodos mediastínicos aumentados de tamaño. Algunos linfonodos axilares bilaterales de hasta 13 mm. Árbol tráqueo bronquial principal permeable. Atelectasia del lóbulo medio. Focos de condensación y atelectasia parcial que comprometen los segmentos lingular inferior y basales posterior y lateral del lóbulo inferior izquierdo. Gruesas bandas atelectásicas en lóbulos inferiores. Pequeña imagen quística en el segmento anterior del lóbulo superior izquierdo. Pequeño nódulo menor a 4 mm sólido en el segmento apical del lóbulo superior derecho. Derrame pleural laminar izquierdo. Pequeña hernia hiatal por deslizamiento. Esqueleto óseo torácico sin lesiones destructivas.
Impresión: Tromboembolismo pulmonar lobar derecho, segmentario y subsegmentario bilateral de aspecto agudo, con algunos signos de sobrecarga ventricular derecha. Focos de condensación y atelectasia en língula y lóbulo inferior izquierdo Atelectasias subsegmentarias bibasales. Atelectasia del lóbulo medio. Derrame pleural laminar izquierdo.